Descripción de hallazgos: Árbol traqueo-bronquial principal permeable. Se ha retirado tubo endotraqueal. Escasas burbujas de gas a nivel de mediastino anterior bilateral y visceral izquierdo. Similar extensión del compromiso pulmonar bilateral, persiste difuso, de predominio medio e inferior, sin embargo, actualmente corresponde casi exclusivamente a vidrio esmerilado y lineales irregulares, con algunas bandas parenquimatosas paralelas a la superficie pleural, sin condensaciones. Algunas bronquiolectasias en la periferia del pulmón izquierdo y del lóbulo superior derecho. Ascenso diafragmático derecho. Corazón de tamaño normal. Derrame pericárdico laminar. Grandes vasos mediastínicos sin alteraciones. No se observa derrame pleural ni neumotórax. No se observan linfonodos mediastínicos aumentados de tamaño. Esqueleto torácico sin lesiones de aspecto agresivo.
Impresión diagnóstica: Resolución casi total del neumomediastino. Disminución del compromiso pulmonar bilateral.